Informe de TC de tórax
Descripción de hallazgos: Neumotórax izquierdo con colapso mayor al 50% del pulmon ipsilateral. Bula en ápice del segmento apicoposterior del lóbulo superior izquierdo Atelectasia cicatricial del lóbulo superior derecho con colapso total de este, adosado al mediastino. El lobulo medio está hiperinsuflado y ocupa la posición habitual del lobulo superior derecho. En el vértice del pulmon derecho (que corresponde a lobulo medio) se observa algunas bulas de pequeño tamaño Árbol tráqueo-bronquial principal permeable. Grandes vasos mediastínicos de trayecto y calibre normal. No se observa derrame pleural. No se observa linfonodos mediastínicos aumentados de tamaño. Corazón de tamaño normal.
Impresión: Neumotórax izquierdo con colapso pulmonar mayor a 50%. Bulas apicales en ambos pulmones. Atelectasia cicatricial del lóbulo superior derecho.